TOMOGRAFÍA COMPUTADA DE TÓRAX

HALLAZGOS:
Vía aérea principal permeable. No se observa imágenes de condensación. Al comparar con estudio anterior han disminuido las opacidades lineales irregulares y el vidrio esmerilado. Persisten los focos fibrosos y de dilatación bronquial sin cambios significativos. No se han agregado focos de relleno alveolar. Algunas áreas de atrapamiento aéreo bilaterales. No se observa derrame pleural ni neumotórax. Material de sutura en la periferia del lóbulo superior derecho asociado a cambios postquirúrgicos pleuropulmonares adyacentes. Grandes vasos mediastínicos de trayecto y calibre normales, con algunas placas de ateromas calcificadas parietales aórticas. Corazón de tamaño normal. Linfonodos mediastínicos levemente aumentados de tamaño.

IMPRESIÓN:
Enfermedad pulmonar intersticial difusa con disminución del compromiso pulmonar al comparar con estudio previo. Ateromatosis cálcica aórtica.